Informe de TC de tórax
Hallazgos: Árbol traqueo-bronquial principal permeable. Pulmones adecuadamente insuflados, sin imágenes de condensación ni nódulos sospechosos. Nódulo poligonal apical derecho (imagen 47) con aspecto de linfonodo intrapulmonar. Superficies pleurales y pericardio sin alteraciones. Corazón de tamaño normal. Grandes vasos mediastínicos de trayecto y calibre normales. Linfonodo hiliar derecho prominente de 10 mm, inespecífico. No se identifican otros linfonodos mediastínicos aumentados de tamaño. Discreta irregularidad del quinto arco costal anterior derecho, que pudiera ser de origen secuelar postraumático. Esqueleto torácico sin lesiones agresivas evidentes. En segmentos visibles del abdomen se aprecian imágenes de aspecto quístico hepáticas y renales, y cambios postquirúrgicos gástricos.
Impresión: Estudio torácico sin hallazgos patológicos significativos. Discreta irregularidad del 5º arco costal anterior derecho, que pudiera ser de origen secuelar traumática.